Tomografía computada de tórax

Descripción de hallazgos:
Árbol traqueo-bronquial principal permeable. Pulmones adecuadamente insuflados. Áreas de condensación peribronquiales en segmentos basales del LII y periferia del segmento basal posterior del LID, de leve mayor tamaño que en examen previo. Nódulos pulmonares calcificados, tres alargados de hasta 10 mm en el segmento ápico-posterior del LSI, otro de 4 mm en la língula y otro de 3 mm en el segmento posterior del LSD, sin cambios respecto a examen previo. Superficies pleurales y pericardio sin alteraciones. Corazón de tamaño normal. Grandes vasos mediastínicos de trayecto y calibre normales. No se observan linfonodos mediastínicos aumentados de tamaño. Pequeña hernia hiatal por deslizamiento. Esqueleto torácico sin lesiones.

Impresión:
Pequeños focos periféricos y centrales de consolidación, de leve mayor tamaño que en examen previo. Nódulos pulmonares calcificados, estables.